Hallazgos:
Pulmones sin imágenes de condensación. Fenómenos atelectásicos en segmento posterior del lóbulo superior derecho. No se observan nódulos pulmonares mayores a 3 mm. Superficies pleurales y pericardio sin alteraciones. Corazón de tamaño normal. Grandes vasos mediastínicos de trayecto y calibre normales. El tronco de la arteria pulmonar mide 29 mm, la aorta ascendente 38 mm y la aorta descendente 28 mm. Ateromatosis calcificada aórtica y de troncos supraaórticos. Linfonodos mediastínicos menores a 10 mm. Nódulo calcificado tiroideo derecho de 6 mm. Pequeñas imágenes nodulares escleróticas de hasta 5 mm en cabeza humeral derecha y cuerpo vertebral T10, que impresionan corresponder a focos de enostosis. Fracturas de aspecto antiguo de 3er a 5to arcos costales anteriores derechos. Fractura consolidada del 10mo arco costal anterior derecho. Extensas proliferaciones óseas de cuerpos vertebrales desde T3 hacia caudal, especialmente hacia su aspecto lateral derecho. Hemangioma del cuerpo vertebral T7. Pequeña hernia hiatal por deslizamiento.

Impresión:
Ateromatosis calcificada aórtica y de troncos supraaórticos. Los hallazgos descritos a nivel vertebral pudieran estar en contexto de hiperostosis esquelética difusa idiomática (DISH).